TOMOGRAFÍA COMPUTADA DE TÓRAX

HALLAZGOS:
Árbol tráqueo-bronquial principal permeable. Pulmones bien insuflados, sin imágenes de condensación. Nódulo de 4 mm en el segmento basal lateral del lóbulo inferior derecho. No se observa derrame pleural. No se observa linfonodos mediastínicos aumentados de tamaño. Grandes vasos mediastínicos de trayecto y calibre normal. Placas de calcio en la pared aórtica y arterias coronarias. Corazón de tamaño normal.

IMPRESIÓN DIAGNÓSTICA:
Pequeño nódulo pulmonar derecho de naturaleza indeterminada. Aterosclerosis aórtica y coronaria.